INFORME DE TC DE TÓRAX
DESCRIPCIÓN DE HALLAZGOS: Examen limitado por presencia de artefactos de movimiento respiratorio de la paciente. Árbol traqueo-bronquial principal permeable. Derrame pleural bilateral de moderada cuantía, mayor a derecha, con atelectasia pasiva parcial del lóbulo inferior derecho. No se observan signos de enfermedad pulmonar difusa. Quistes pulmonares subpleurales en los segmentos superiores del LID y LII, respectivamente. Nódulo calcificado de 2 mm. en el segmento lateral del LSI, benigno. adenopatías cervicales , y mediastínicas Corazón de tamaño aumentado con leve cantidad de derrame pericárdico. Calcificación del anillo de la válvula mitral. Tronco de la arteria pulmonar dilatado hasta 35 mm. Los restantes grandes vasos mediastínicos son de trayecto y calibre normales. Ateromatosis calcificada de arterias aorta y coronarias. Marcapasos bicameral localizado en pared torácica anterosuperior izquierda, con electrodos posicionados en AD y VD. Cambios degenerativos de columna dorsal.
IMPRESIÓN: Sin evidencias de enfermedad pulmonar difusa fibrosante. Derrame pleural bilateral, mayor a derecha. Adenopatías cervicales y mediastínicas de aspecto inespecífico.